Tomografía computada de tórax
Descripción de hallazgos: Árbol traqueobronquial principal permeable. Pequeños focos de vidrio esmerilado en de distribución periférica en los segmentos basales de ambos lóbulos inferiores, mayores a izquierda. No se observan condensaciones. Superficies pleurales y pericardio sin alteraciones. Corazón de tamaño normal. Grandes vasos mediastínicos de trayecto de calibre normal. No se identifican linfonodos mediastínicos mayores de 10 mm. No se observan lesiones óseas de aspecto agresivo.
Impresión: Opacidades en vidrio esmerilado en ambos lóbulos inferiores, inespecíficas.